TC de tórax
Descripción de hallazgos: Se obtuvo un adecuado contraste a nivel del tronco y las ramas de la arteria pulmonar. El tronco de la arteria pulmonar es de calibre normal, alcanzando 2.2 cm. Se observan múltiples defectos de llene a nivel de la rama para el segmento anterior del LSD, arteria interlobar derecha, extendiéndose hacia las lobares media e inferior y rama para el segmento lingular inferior. La relación del diámetro entre el ventrículo derecho y el ventrículo izquierdo es menor a 1. No observo derrame pericárdico. Corazón de tamaño global normal. Aorta torácica de calibre conservado. No observo derrame pleural. A nivel del parénquima pulmonar no se demuestra foco de condensación ni nódulos.
Impresión: Tromboembolismo pulmonar de nivel lobar, múltiple. No observo evidencias de disfunción del ventrículo derecho en este estudio.